Hallazgos:
Árbol traqueo bronquial principal permeable. Pulmones bien insuflados. No se observan focos de condensación ni nódulos de aspecto sospechoso. Banda atelectásica subsegmentaria en el LII. Nódulo de menos de 4mm en el segmento basal anterior del lóbulo inferior izquierdo. Tenue patrón de atenuación en mosaico en las regiones basales, e puede estar en contexto de obstrucción bronquial. Grandes vasos mediastínicos de calibre normal. Placas ateromatosas cálcica aórticas y de troncos supraaórticos. Corazón levemente aumentado de tamaño. No se observa derrame pleural ni pericárdico. No se identifican linfonodos aumentados de tamaño.

Impresión diagnóstica:
Tenue patrón de atenuación en mosaico puede corresponder a cambios obstructivos de la vía aérea distal. Ateromatosis cálcica aórtica y de troncos supraaórticos.